TC DE TÓRAX

DESCRIPCIÓN DE HALLAZGOS:
Se logra adecuado contraste de arterias pulmonares y arterias segmentarias. No se observan defectos de llene sugerentes de trombos. La relación entre ventrículo derecho e izquierdo es menor 1. No se observa desviación tabique. Grandes vasos mediastínicos de trayecto y calibre normal. Corazón de tamaño normal. Leve derrame pericárdico. No se observa linfonodos mediastínicos aumentados de tamaño. Árbol tráqueo-bronquial principal permeable. Leve engrosamiento bronquial bilateral. Pulmones bien insuflados, con áreas de aumento de densidad en vidrio esmerilado de predominio central, mayor a derecha, con aspecto de empedrado. Condensación bibasales que impresionan de carácter atelectásico. Derrame pleural bilateral, mayor a derecha.

IMPRESIÓN:
Las alteraciones visibles en el parénquima son compatibles con edema pulmonar. Derrame pleural bilateral. Derrame pericárdico leve.